Informe de TC de tórax
Antecedentes: Control micobacteria diseminada.
Descripción de hallazgos: Persisten pequeñas opacidades parenquimatosas en el lóbulo superior izquierdo y lóbulo medio. No han aparecido focos de condensación o nódulos. Se ha resuelto el derrame pleural bilateral. Corazón y grandes vasos sin cambios. Persisten las adenopatías hiliares, mediastínicas y retrocrudales, la de mayor tamaño adyacente a la aorta descendente de 17 mm La adenopatía cervical inferior izquierda de 16 mm, sin cambios. Estructura ósea sin lesiones.
Impresión: Resolución del derrame pleural. Adenopatías mediastínicas, hiliares y cervical inferior izquierda sin cambios.